Informe de TC de tórax

Descripción de hallazgos:
Examen técnicamente adecuado, con buena opacificación de la arteria pulmonar y sus ramas. No se observan defectos de llene en el árbol arterial pulmonar compatibles con trombos. Tronco de la arteria pulmonar de 20 mm de diámetro. Cámaras cardiacas de tamaño conservado, con relación VD/VI < 1. Grandes vasos mediastínicos sin alteraciones. Pericardio sin alteraciones significativas. Derrame pleural bilateral moderado a derecha y leve a izquierda. No se observan linfonodos mayores de 10 mm en el mediastino. Árbol traqueo-bronquial principal permeable. Bronquiectasias y atelectasia de aspecto residual de segmentos apical y posterior del lóbulo superior derecho, sin variaciones. Numerosas masas y nódulos pulmonares sólidos bilaterales, algunos de ellos con densidad cálcica, el de mayor tamaño mide 42 x 30 mm en el segmento apicoposterior del LSI, asociado a engrosamiento pleural nodular neoplásico predominantemente a izquierda con un conglomerado de mayor tamaño de aproximadamente 110 x 53 mm, de significativo mayor tamaño y número que en estudio anterior. Opacidades el patrón en vidrio esmerilado, con áreas de engrosamiento septal interlobulillar del segmento anterior y apicoposterior del lóbulo superior izquierdo, este último asociado a nódulos de aspecto secundario. Espondilosis dorsal multisegmentaria, no se observan lesiones destructivas. Reservorio de quimioterapia adyacente al pectoral derecho con catéter, cuyo extremo distal se encuentra en vena cava superior. Numerosas lesiones calcificadas del parénquima hepático, la de mayor tamaño a derecha mide 106 x 99 mm, de aspecto secundario, sin variaciones.

Impresión diagnóstica:
Examen sin evidencia de tromboembolismo pulmonar agudo. Masas y nódulos pulmonares bilaterales de origen secundario, asociado a engrosamiento pleural neoplásico izquierdo, de significativo mayor tamaño y número que en estudio anterior. Opacidades en vidrio esmerilado del pulmón izquierdo, asociado a engrosamiento septal, que pueden estar en contexto neoplásico, posiblemente con un proceso hemorrágico o inflamatorio-infeccioso sobreagregado. Derrame pleural bilateral moderado a derecha y leve a izquierda, no visible en estudio previo.